TC DE TÓRAX
DESCRIPCIÓN DE HALLAZGOS: Arteria pulmonar adecuadamente contrastada, no presenta defectos de llene. Tronco de la arteria pulmonar de calibre normal. Corazón de tamaño normal. Relación VD/VI < 1 Árbol tráqueo-bronquial principal permeable. Grandes vasos mediastínicos de trayecto y calibre normal. Pulmones bien insuflados, sin sombras de condensación ni nódulos. Extenso enfisema paraseptal y centro acinar. No se observa derrame pleural. Se identifican linfonodos en ventana aorto-pulmonar y para-traqueales izquierdos. Calcificaciones en el plano valvular aortico. Puente aorto coronario. Suturas metalicas esternales.
IMPRESIÓN: Examen negativo para TEP. Enfisema pulmonar.